TC DE TÓRAX
DESCRIPCIÓN DE HALLAZGOS: Vía aérea principal permeable. Pulmones adecuadamente insuflados, no se observan focos de condensación. Los pequeños nódulos que se controlan ubicados en segmento apicoposterior de lóbulo superior izquierdo, anteromedial del lóbulo inferior izquierdo y segmento anterior del lóbulo superior derecho no presentan cambios respecto estudio previo, midiendo hasta 4 mm (imagen 123, 203 y 100 respectivamente). No han aparecido nuevos nódulos. No se observa derrame pleural. Corazón de tamaño normal. Arteria pulmonar mide 26 mm de diámetro. Grandes vasos mediastínicos de trayecto normal. Pequeña calcificación en la raíz aórtica. No se observa linfonodos mediastínicos ni axilares aumentado de tamaño. Prótesis de húmero izquierdo. Esqueleto torácico sin lesiones destructivas.
IMPRESIÓN: Estabilidad de nódulos pulmonares que se controlan.